Informe de TC de tórax
Descripción de hallazgos: Persiste sin cambios significativos en magnitud y extensión el engrosamiento parietal aórtico circunferencia conocido, comprometiendo desde la raíz aórtica hasta la aorta descendente y con extensión a segmentos proximales de los troncos supraaórticos, principalmente de la arteria subclavia izquierda y segmento proximal de las arterias coronarias derecha e izquierda, con mínimo aumento de densidad del tejido adiposo circundante. También persisten sin cambios significativos las placas ateromatosas parcialmente calcificadas en todas las porciones de la aorta torácica, arterias coronarias y subclavia izquierda, así como también las placas hipodensas de la aorta descendente torácica ulcerada conocidas. No se identifica derrame pleural ni pericárdico. Árbol traqueo-bronquial principal permeable. Atelectasias bibasales subsegmentarias. Han desaparecido las opacidades en vidrio esmerilado en el segmento superior del LID y basal lateral del LII , así como también el pequeño foco de condensación periférico en el lóbulo inferior derecho. Resto del estudio no muestra nuevos hallazgos de relevancia para consignar.
Impresión diagnóstica: Extensa aortitis, con extensión a troncos supraaórticos y origen de las arterias coronarias, en el contexto de arteritis de células gigantes (diagnostico reciente por biopsia), sin cambios significativos respecto a estudio previo.